INFORME DE TC DE TÓRAX
HALLAZGOS: Árbol tráqueo-bronquial principal permeable. Grandes vasos mediastínicos de trayecto y calibre normal. Nodulo de 2 mm en el segmento apical del lobulo superior derecho. Nodulo de 2 mm en el segmento posterior del lobulo superior derecho. Nódulo de No se observa derrame pleural. No se observa linfonodos mediastínicos aumentados de tamaño. Corazón de tamaño normal. Nodulo de 9 mm y 12 mm en la región mamaria derecha derecha.
IMPRESIÓN: Pequeños nódulos pulmonares de naturaleza indeterminada